Tomografía computada de tórax

Antecedentes clínicos de lipoma infraclavicular. Estudio prequirúrgico. Hallazgos. Tráquea y bronquios de calibre normal, permeables. Nódulo sólido de 4 mm en el segmento basal lateral del lóbulo inferior derecho . No se identifica otras lesiones nodulares pulmonares ni áreas de condensación. No hay evidencias de derrame pleural. Engrosamiento pleural de los casquetes apicales. Corazón de tamaño normal. Arteria pulmonar de calibre conservado. Aorta de calibre normal, con placas de ateroma hipodensas en las paredes No se identifica adenopatías mediastínicas ni axilares. Lesión con densidad de tejido adiposo 8,3 x 5,3 cm en sus diámetros mayores en el plano axial, en profundidad a músculo pectoral mayor y menor izquierdos, bien definida con fina capsula, polilobulada, se ubica inmediatamente infraclavicular, desplaza pero no invade estructuras musculares adyacentes y se extiende hacia la región cervical inferior ipsilateral. Se identifica una segunda lesión en plano intermuscular de 25 mm de estirpe lipomatosa en profundidad al músculo serrato anterior derecho. Restantes planos musculares sin lesiones. No se identifica lesiones óseas destructivas.

Impresión:
Tumores de estirpe lipomatosa en profundidad a musculatura pectoral izquierda y en plano intermuscular de la pared torácica lateral derecha. Pequeño nódulo pulmonar del lóbulo inferior derecho, inespecífico. Ateromatosis aórtica.